TC de tórax

Descripción de hallazgos:
Examen técnicamente adecuado, con buena opacificación de la arteria pulmonar y sus ramas. Defectos de llene en ramas segmentarias basales anterior y lateral del LID, en la rama basal posterior del LII y língula, que dilata discretamente el lumen, compatible con trombo de aspecto agudo. Tronco de la arteria pulmonar normal, de 24 mm de diámetro. Cámaras cardiacas de tamaño conservado, con relación VD/VI mayor de 1. desviación del tabique IV a izquierda. Aorta torácica de trayecto y calibre normal. No se observan linfonodos mediastínicos aumentados de tamaño. Superficies pleurales y pericardio sin alteraciones. Árbol traqueo-bronquial principal permeable. Arquitectura pulmonar conservada, sin imágenes de condensación ni nódulos. Tenues áreas de vidrio esmerilado por fenómeno hipoventilatorio. Esqueleto torácico sin lesiones.

Impresión:
Tromboembolismo pulmonar segmentario de aspecto agudo, con signos de sobrecarga ventricular derecha.